Tomografía computada de tórax
Descripción de hallazgos: Vía aérea principal permeable. Pulmones parcialmente hipoinsuflados. Condensación - atelectasia de la base pulmonar izquierda. Bandas atelectásicas en el lóbulo medio y língula. Tenues opacidades en vidrio esmerilado peribroncovasculares en los lóbulos inferiores, predominantemente en los segmentos superiores, inespecíficos. No se identifican nódulos sospechosos. Nódulo cisural derecho de 6 mm (imagen 208), compatible con linfonodo intrapulmonar. No se observa derrame pleural ni pericárdico. Grandes vasos mediastínicos permeables y de calibre normal. Corazón de tamaño normal. No se identifican linfonodos mayores de 10 mm. No se observan lesiones óseas de aspecto agresivo. Pequeña hernia hiatal. Clip en el lecho vesicular.
Impresión: Condensación - atelectasia basal del lóbulo inferior izquierdo. Pequeña hernia hiatal.